Informe de TC de tórax
Hallazgos: Árbol traqueobronquial principal permeable. Engrosamiento difuso de las paredes bronquiales. Banda atelectásica apical izquierda con algunas calcificaciones, sin cambios significativos, impresiona secuelar. Nódulo calcificado de 6 mm en el segmento apicoposterior del LSI, ya presente en estudio previo, de aspecto benigno (Imagen 80). Retículo periférico en porciones en decúbito que cambia con la posición. Parénquima pulmonar sin imágenes de condensación ni nódulos sospechosos. No se aprecia derrame pleural. Corazón de tamaño normal. Pericardio sin alteraciones. Calcificaciones de arterias coronarias. Grandes vasos mediastínicos de trayecto y calibre normales. Placas calcificadas en la aorta y vasos supraaórticos. No se observa linfonodos mediastínicos aumentados de tamaño. Calcificación pequeña en linfonodo subcarinal. No se aprecia lesiones óseas traumáticas ni destructivas.
Impresión: Sin imágenes de primario pulmonar evidente en este estudio. Nódulo y banda atelectásica en LSI, y calcificación subcarinal que pueden corresponder a secuelas de infección granulomatosa. Ateromatosis aortocoronaria y de vasos supraaórticos. Mínima alteración pulmonar intersticial sin caracteres de especificidad.